Descripción de hallazgos:
Vía aérea principal permeable. Atelectasia parcial con bronquiectasias en el lóbulo superior derecho. No se observa focos de condensación. Pequeñas bronquiectasias y algunas densidades centrolobulillares en el segmento superior del lóbulo inferior derecho y segmento apicoposterior de lóbulo superior izquierdo, de aspecto inflamatorio. No se observa nódulos pulmonares sospechosos. No se observa derrame pleural. Grandes vasos mediastínicos permeables, de calibre conservado. Corazón levemente aumentado tamaño. Calcificaciones parietales aórticas, y en troncos supraaórticos en arterias coronarias. No se observa adenopatías mediastínicas. Marcapasos en región pectoral izquierdo con electrodos con extremo distales en aurícula y ventrículo derechos. Calcificaciones mamarias bilaterales. Esqueleto torácico sin lesiones destructivas.

Impresión diagnóstica:
Atelectasia cicatricial del lóbulo superior derecho. Ateromatosis aortocoronaria.